Informe de TC de tórax

Hallazgos:
Tráquea y bronquios principales permeables. Nódulo densamente calcificado de 1 cm en el segmento apical del lóbulo superior derecho. Otros nódulos calcificados de menor tamaño en ambos campos pulmonares. No observo nódulos ni masas pulmonares sospechosas. Enfisema pulmonar de carácter leve asociado a alteración intersticial inespecífica en las bases pulmonares. No observo derrame pleural ni neumotórax. La aorta torácica es de calibre normal, el segmento ascendente mide 33 mm, el descendente 28 mm, se advierte leves calcificaciones cercanas al plano de la válvula aórtica, ausencia de calcificaciones en la aorta ascendente y leve calcificación del arco aórtico en la cara inferior, la aorta descendente no muestra calcificación significativa. Origen convencional de los troncos supraaórticos. Linfonodos de tamaño límite (hasta 8 mm en la ventana aortopulmonar y paratraqueal inferior). Extensa calcificación coronaria. Pericardio fino sin derrame.

Impresión:
Enfisema pulmonar asociado a alteración intersticial inespecífica compatibles con exposición crónica al humo de tabaco. Múltiples nódulos pulmonares calcificados sugerentes de granulomas. Leve ateromatosis de la aorta torácica expresada en el arco. Extensas calcificaciones coronarias.